TC DE TÓRAX
HALLAZGOS: Se obtiene contraste adecuado de la arteria pulmonar y sus ramas. No se observa defecto de llene sugerente de trombo hasta ramas segmentarias. Tronco de la arteria pulmonar de calibre normal. Cámaras cardíacas de tamaño normal. No se observa foco de condensación pulmonar. No se observa neumotórax ni evidencias de derrame pleural. Nódulos de 3 mm. de diámetro en el segmento apical del lóbulo superior derecho. El árbol tráqueo bronquial principal se observa permeable. Las estructuras vasculares mediastínicas no presentan alteraciones. No se observa linfonodos mediastínicos aumentados de tamaño.
IMPRESIÓN: Examen negativo para tromboembolismo pulmonar. Pequeño nodulo pulmonar de naturaleza indeterminada.